TC DE TÓRAX

HALLAZGOS:
Árbol traqueo-bronquial principal permeable. Imagen de condensación que compromete lóbulo medio. Bandas atelectásicas bibasales. Superficies pleurales y pericardio sin alteraciones. Nódulo calcificado de 5 mm (imagen 43) en segmento apical LSD y de 4 mm en LII. Corazón de tamaño normal. Grandes vasos mediastínicos de trayecto y calibre normales. Linfonodos paratraqueales, hiliares derechos y cisurales de hasta 8 mm de aspecto reactivo. Imagen nodular en mama derecha con pequeños clips adyacentes. Pequeña hernia hiatal Quiste riñón derecho

IMPRESIÓN DIAGNÓSTICA:
Foco de condensación en lóbulo medio. Bandas atelectásicas bibasales Linfonodos de aspecto reactivo